Informe de TC de tórax

Descripción de hallazgos:
Moderado derrame pleural izquierdo, sin evidencia de encapsulamiento. En este estudio limitado sin medio de contraste no se demostró engrosamiento pleural. Derrame pleural derecho leve, con componente intracisural. Aorta y arteria pulmonar de calibre normal, calcificación moderada del arco aórtico y arterias coronarias. Corazón de tamaño normal. Elevación del hemidiafragma izquierdo. Vía aérea central permeable, atelectasia pasiva de segmentos basales del lóbulo inferior izquierdo. No observo consolidación parenquimatosa pulmonar.

Impresión:
Derrame pleural bilateral mayor a izquierda. Elevación del hemidiafragma izquierdo, atelectasia pasiva del lóbulo inferior izquierdo. Ateromatosis aórtica y coronaria.